TC de tórax
Antecedentes clínicos de lupus y artritis reumatoide. Cuadro viral sobreagregado. CA de mama operado. Hallazgos. Tráquea y bronquios de calibre normal, permeables. Leve engrosamiento de las paredes bronquiales en bronquios centrales y segmentarios. En el pulmón derecho se observan dos lóbulos pulmonares, parcialmente diferenciados. Atelectasia subsegmentaria en lóbulo inferior derecho. En el espesor de esta se observa una vena pulmonar que se dirigen hacia la superficie diafragmática sin reconocer su sitio de drenaje. No se reconocen lesiones nodulares pulmonares ni áreas de condensación. Reborde pleurales lisos, sin evidencia de derrame. Corazón de tamaño normal. No hay evidencias de derrame pericárdico. Arteria pulmonar de 29 mm. Aorta ascendente de 27 mm, de calibre y trayecto normales. Vena cava superior y tronco vasculares supraaórticos permeables. No se reconocen adenopatías en mediastino. Pared torácica sin lesiones. No se identifican lesiones óseas. Diminución difusa coeficiente de los de mayor, con caracteres de esteatosis. Lesión quística esplénica de 11 mm.
Impresión: Leve engrosamiento de las paredes bronquiales bilateral, probablemente inflamatorio. Malformación bronquial con dos lóbulos en el pulmón derecho. Pequeña vena inferior derecha con posible drenaje sistémico. Aumento de calibre de la arteria pulmonar sugerente de hipertensión pulmonar. Esteatosis hepática difusa.